Informe de TC de tórax
Descripción de hallazgos: Cambios postquirúrgicos de interposición enteral mediastínica anterior retroesternal y faringo-entero anastomosis en región cervical lateral izquierda. Elementos de sutura en margen lateral. Tras la administración de medio de contraste dado por vía oral, se identifica una filtración hacia el esófago torácico a nivel cervical inferior izquierdo, donde se reconoce una fístula de aproximadamente 8 mm de extensión y 2 mm de diámetro. No se observa colecciones cervicales circundantes. Sonda nélaton ingresando por la región cervical lateral izquierda, lateral a la glándula tiroides, con curso través del el lumen del esófago, este último persiste de paredes levemente engrosadas en forma difusa, con medio de contraste en su interior, sin evidencia de filtraciones mediastínicas ni colecciones. Vía aérea principal permeable. Persiste la tenue opacidad nodular con atenuación en vidrio esmerilado en el segmento anterior de lóbulo superior derecho, actualmente de 9 mm, de menor tamaño que en estudio previo. No se reconoce focos de condensación. No se identifica derrame pleural ni neumotórax. Grandes vasos mediastínicos permeables y de calibre conservado. Corazón de tamaño normal. No se observa derrame pericárdico. No se identifica adenopatías hiliares o mediastínicas. Esqueleto sin lesiones.
Impresión diagnóstica: Cambios postquirúrgicos de faringo-entero anastomosis, con una fístula entero-esofágica a nivel cervical lateral izquierdo, sin colecciones circundantes. Opacidad nodular en vidrio esmerilado del lóbulo superior derecho, de menor tamaño.